Tomografía computada de tórax

Hallazgos:
Traqueostomía bien posicionada. Persisten algunas secreciones en la tráquea proximal a la cánula. Árbol bronquial principal permeable. Reexpansión del pulmón derecho, con resolución del neumotórax. En campo pulmonar izquierdo sin embargo se observa aumento del neumotórax, actualmente de leve a moderada cuantía. Practicamente se han resuelto las condensaciones del segmento posterior del lóbulo superior derecho y disminución de las del lóbulo inferior derecho y la língula. Han aparecido opacidades parcheadas en vidrio esmerilado de localización periférica en lóbulo superior izquierdo. Catéter tipo Pigtail pleural derecho, con extremo distal subpulmonar en el lóbulo medio. Tubo pleural izquierdo con extremo distal en la língula. Derrame pleural laminar izquierdo. Sonda enteral infradiafragmática. Resto del examen sin variación significativa.

Impresión:
Aumento del neumotórax izquierdo y expansión del pulmón derecho. Han aparecido opacidades en vidrio esmerilado en el lóbulo superior izquierdo. Disminución de los focos de condensación bilaterales. Leve derrame pleural izquierdo.